TC de tórax
Descripción de hallazgos: Vía aérea central permeable. Bronquiectasia aislada en el segmento basal posterior del lóbulo inferior izquierdo. No se observan focos de condensación. Vidrio esmerilado peribroncovascular en el lóbulo inferior izquierdo. Densidades micronodulares centrolobulillares periféricas en el lóbulo superior derecho, posiblemente inflamatorias de la vía aérea pequeña. Nódulo sólido subpleural de 6 mm en el segmento basal lateral del lóbulo inferior izquierdo (imagen 136). Trazas de enfisema centrolobulillar, de predominio en el pulmón izquierdo. Superficies pleurales y pericardio sin alteraciones. Corazón de tamaño normal. Grandes vasos mediastínicos de trayecto y calibre normales. No se observa linfonodos mediastínicos aumentados de tamaño. Esqueleto torácico sin lesiones destructivas evidentes.
Impresión: Vidrio esmerilado del lóbulo inferior izquierdo, que puede ser de origen inflamatorio. Nódulo pulmonar basal izquierdo de naturaleza indeterminada.